Tomografía computada de tórax

Antecedentes:
Nódulo en el LSD. Se dispone de exámenes previos para comparar. Ultimo CT de 29/08/18. Neoplasia recto operado

Descripción de hallazgos:
Vía aérea principal permeable. Pulmones sin imágenes de condensación. El nódulo solido apical derecho no presenta cambios de morfología ni tamaño respecto a previo. Ha aparecido un patrón micronodular difuso predominantemente en vidrio esmerilado, mayor en los lóbulos superiores, con compromiso de los septos, superficies pleurales y cisuras. No se observa derrame pleural ni pericárdico. Grandes vasos mediastínicos de trayecto y calibre normal. Ateromatosis calcificada aorto-coronaria. No se observa linfonodos mayores de 10 mm. Espondilosis dorsal, no se observan lesiones óseas destructivas ni traumáticas. En los segmentos abdominales visibles se visualiza litiasis renal izquierda de 6 mm.

Impresión:
Nódulo pulmonar apical derecho se mantiene sin cambios. Aparición de un patrón micronodular perilinfático, inespecífico. Entre los diagnósticos diferenciales considerar enfermedad granulomatosa, parece menos probable una bronquiolitis folicular. Ateromatosis calcificada aorto-coronaria.